TC de tórax
Descripción de hallazgos: Vía aérea central permeable. Parénquima pulmonar adecuadamente insuflado, sin imagen de condensación. Nódulo triangular de la cisura mayor derecha, de 5 mm (imagen 200) con características de linfonodo típico. No se evidencia adenopatías mediastínicas ni hiliares. Superficies pleurales, pericardio sin alteraciones. En cuanto a la estructura ósea observo múltiples lesiones escleróticas vertebrales , en esternón y las costillas compatible con implantes.
Impresión: Compromiso óseo secundario de primario conocido. Ateromatosis aórtica.